INFORME DE TC DE TÓRAX
HALLAZGOS: Cáncer de colon etapa III, seguimiento. Se compara con exámenes previos, último de marzo de 2019. Hallazgos. Vía aérea principal permeable. Engrosamiento difuso de las paredes bronquiales. No se observa focos de condensación ni nódulos de carácter sospechoso. Leve enfisema pulmonar paraseptal. Pequeñas densidades lineales y micronodulares con algunas calcificaciones, de ubicación peribronquiolar periféricas bibasales, que han permanecido estables desde 2016, inespecíficas. No se identificó derrame pleural. Menor calibre de la vena yugular interna derecha, posiblemente secuela de trombosis. Restantes vasos mediastínicos permeables y de calibre normal. Corazón de tamaño normal, no se observa derrame pericárdico. Tampoco se identifica adenopatías según criterio de tamaño. Nódulo con densidad tejido adiposo en el plano muscular de la pared posterolateral del tórax a derecha, con una fina cápsula, de aproximadamente 63 mm en su eje mayor en el plano axial. Sin lesiones óseas de carácter agresivo.
IMPRESIÓN: Sin evidencia de diseminación torácica. Resto del estudio sin cambios.